TOMOGRAFÍA COMPUTADA DE TÓRAX
DESCRIPCIÓN DE HALLAZGOS: Catéter venoso yugular izquierdo, con el extremo distal insinuado en la vena cava superior. Se identifica contenido de densidad líquida en el al bronquio principal izquierdo, que produce una atelectasia masiva de todo el pulmón ipsilateral. Atelectasia casi completa del lóbulo inferior derecho. Ya no se identifica los focos de relleno alveolar en el pulmón derecho, visualizados al estudio previo. Persisten las áreas de vidrio esmerilado mal definidas en el pulmón derecho, de predominio en el lóbulo superior y medio derechos, de menor magnitud. Persiste sin cambios el moderado - severo enfisema centrolobulillar. Leve derrame pleural bilateral, de mayor cuantía a derecha. No se identifica neumotórax. Leve cantidad de líquido perihepático y periesplénico. El resto del estudio no muestra nuevos hallazgos de relevancia que consignar.
IMPRESIÓN: Atelectasia masiva del pulmón izquierdo, posiblemente secundaria a contenido líquido en el bronquio principal ipsilateral. Derrame pleural bilateral de leve cuantía, de mayor magnitud a derecha. Moderado enfisema. Leve cantidad de líquido perihepático y periesplénico.